TC de tórax
Hallazgos: Infiltrado en parche bilateral, infeccioso versus neoplásico, síndrome consuntivo, síndrome febril, masa biliar en estudio. Se dispone de imágenes de 24 de julio de 2019. Hallazgos. Vía aérea principal permeable. Tapones mucosos en bronquios segmentarios del lóbulo superior derecho. Persiste extenso compromiso alveolar caracterizado por condensaciones nodulares confluentes y nódulos, la mayoría rodeados de vidrio esmerilado, con distribución aleatoria, las condensaciones de mayor tamaño se ubican en la periferia de los lóbulos superiores y presenta cierta variación respecto imágenes previas, algunas han disminuido de tamaño. Aumento del vidrio esmerilado del lóbulo inferior derecho. No se observa derrame pleural. Grandes vasos mediastínicos permeables y calibre normal. Corazón de tamaño normal, no se observa derrame pericárdico. No se identifica adenopatías según criterio tamaño en el mediastino. Pequeñas adenopatías hiliares bilaterales de hasta 10 mm. Sin lesiones óseas de carácter sustitutivo. Marcada dilatación de la vía biliar intra y extrahepática central. Algunas adenopatías en el ligamento gastrohepático de hasta 10 mm.
Impresión: Extenso compromiso alveolar multifocal según lo descrito, que puede ser de origen neoplásico. Adenopatías hiliares. Dilatación de la vía biliar intra y extrahepática. Adenopatías intraabdominales.